Descripción de hallazgos:
Vía aérea principal permeable. No se observa focos de condensación. Atelectasia en el segmento basal anteromedial del lóbulo inferior izquierdo. No se identifica nódulos pulmonares sospechosos. Leve derrame pleural izquierdo. Grandes vasos mediastínicos de calibre conservado. Calcificaciones parietales aórticas. Catéter central derecho con extremo distal en aurícula derecha. Corazón de tamaño normal, sin derrame pericárdico. Calcificaciones coronarias. Linfonodos mediastínicos, hiliares y axilares de tamaño normal. Esqueleto torácico sin lesiones traumáticas o destructivas evidentes.

Impresión:
Leve derrame pleural izquierdo. Ateromatosis aortocoronaria.